HALLAZGOS:
Árbol tráqueo-bronquial principal permeable. Grandes vasos mediastínicos de trayecto y calibre normal. Hemidiafragma izquierdo ascendido, bajo este se observa el estomago dilatado, con presencia de gran cantidad de material estercoraceo en su interior. El pulmón izquierdo se encuentra disminuido de volumen, con atelectasia basal en el lóbulo inferior. Pulmón derecho bien insuflado, con finas bandas lineales basales. No observo nódulos. No se observa derrame pleural. No se observa linfonodos mediastínicos aumentados de tamaño. Corazón de tamaño normal.

IMPRESIÓN:
Paralisis diafragmatica izquierda. Atelectasia pasiva basal izquierda.